TC de tórax
Hallazgos: Vía aérea principal permeable. No se observa focos de condensación. Pequeño nódulo calcificado de 3 mm en el segmento superior del lóbulo inferior derecho, benigno. Superficie pleural lisa. No se identifica derrame pleural. Adherencias pleuro-pulmonares basales posteriores izquierdas. Corazón de tamaño normal. Grandes vasos mediastínicos de calibre normal. No se identifican adenopatías mediastínicas. Discretos cambios degenerativos de la columna dorsal. No se observa lesiones destructivas óseas.
Impresión: Examen sin hallazgos patológicos.